Informe de TC de tórax

Descripción de hallazgos:
Enfisema y enfermedad pulmonar intersticial, sin variaciones significativas al comparar con estudio previo. Los nódulos pulmonares bilaterales compatibles con lesiones secundarias, no presentan variaciones en su morfología y tamaño. No han aparecido otros nódulos. En ambos campos pulmonares se observan algunos focos de relleno alveolar que se rodean de un halo en vidrio esmerilado, hallazgo que es más destacado en las regiones superiores de los lóbulos inferiores. Los focos de condensación que se visualizaban en Mayo del 2010 ya no se observan, aunque estas opacidades de condensación actuales son similares a las visibles en estudio previo. No se observan signos de compromiso intersticial. Grandes vasos de configuración y calibre normal. Ateromatosis aórtica y de arterias coronarias. Corazón de tamaño normal. No se observa aumento de tamaño de linfonodos mediastínicos.

Impresión:
Nódulos pulmonares estables al comparar con estudio anterior. Focos de condensación pulmonar bilateral que son concordantes con la sospecha de un compromiso infeccioso por aspergilus. Enfermedad pulmonar intersticial y enfisema sin variaciones. Ateromatosis aórtica y de arterias coronarias.